TC de tórax
Descripción de hallazgos: Árbol traqueo-bronquial principal permeable. Pulmones sin imágenes de condensación ni nódulos mayores de 5mm. Dos nódulos calcificados de 2 mm en língula y segmento superior del LII, benignos. Nódulo subpleural calcificado de 3 mm del segmento apicoposterior del LSI, benigno. Bandas atelectásicas en lóbulo superior derecho y língula. Mínimo enfisema paraseptal. Superficies pleurales y pericardio sin alteraciones. Corazón de tamaño conservado. Calcificaciones coronarias. Tronco de la arteria pulmonar mide 30 mm, resto de los grandes vasos mediastínicos de calibre normal. Aorta elongada, con placas de ateroma calcificadas. No se observa linfonodos mediastínicos aumentados de tamaño. Pequeños linfonodos calcificados en el hilio izquierdo. Marcada hipercifosis y cambios degenerativos de la columna dorsal. No se observa lesiones óseas destructivas. Imagen osteolítica de bordes escleróticos en el manubrio esternal, de aspecto no agresivo. Calcificaciones y clip quirúrgico en la región mamaria izquierda. Pequeña calcificación mamaria derecha.
Impresión: Ateromatosis aortocoronaria. Mínimo enfisema pulmonar.